Descripción de hallazgos:
Examen técnicamente adecuado, con buena opacificación de la arteria pulmonar y sus ramas. Defectos de llene luminal central en ramas segmentarias de la arteria pulmonar derecha para el lóbulo superior y lóbulo medio sugerente de trombos, sin áreas parenquimatosas sugerentes de infarto-hemorragia. Tronco de la arteria pulmonar de 33 mm de diámetro. Cardiomegalia global, con relación VD/VI < 1. Prótesis valvular mitral. Marcapaso en el subcutáneo del hemitórax superior izquierdo, con electrodo con extremo distal en el VD. Alambres de esternorrafia continuos. Algunos clips metálicos en el mediastino anterior. Grandes vasos mediastínicos sin alteraciones. Linfonodo paratraqueal inferior derecho de 13 mm. Superficies pleurales y pericardio sin alteraciones. Árbol traqueo-bronquial principal permeable. Engrosamiento bronquial difuso bilateral. Atelectasias subsegmentarias bilaterales, de predominio en lóbulo medio. Sin imágenes de condensación. Nódulos en vidrio esmerilado centrolobulillares bilaterales. Nódulo subsólido adyacente a la superficie pleural de 7 mm en el lóbulo superior izquierdo (imagen 226). Esqueleto torácico sin lesiones traumáticas ni infiltrativas evidentes.

Impresión:
Hallazgos compatibles con tromboembolismo pulmonar agudo de ramas segmentarias de la arteria pulmonar derecha para el lóbulo superior y medio, sin signos de sobrecarga del VD. Dilatación del tronco de la arteria pulmonar, lo cual sugiere hipertensión pulmonar. Nódulos centrolobulillares y engrosamiento bronquial difuso que impresionan estar en el contexto de bronquiolitis. Cardiomegalia. Prótesis valvular mitral. Marcapaso unicameral con electrodo situado. Nódulos subsólido en el lóbulo superior izquierdo, inespecífico.